Tomografía computada de tórax
Descripción de hallazgos: Árbol traqueo-bronquial principal permeable. Enfisema pulmonar centrolobulillar y paraseptal con bulas pulmonares. Signos de una enfermedad intersticial fibrosa con opacidades irregulares y reticulares intralobulillares de predominio periférico, bronquiectasias por tracción y panalización de predominio inferior. Al comparar con examen anterior ha aumentado el compromiso fibroso. Asociado a este patrón se observan focos de aumento de densidad en vidrio esmerilado que son predominantes en las regiones medias y superiores. Superficies pleurales sin alteraciones. Corazón de tamaño normal. Calcificaciones parietales aorticas, troncos principales aorticos y coronarias. Calcificaciones en la válvula aortica y anillo valvular mitral. Grandes vasos mediastínicos de trayecto normales. Tronco de la arteria pulmonar mide 33 mm. Linfonodos mediastínicos levemente aumentados de tamaño. Esqueleto torácico sin lesiones.
Impresión: Enfisema asociado a fibrosis pulmonar, con signos de progresión de la fibrosis al comparar con estudio del año 2008. El patrón en vidrio esmerilado puede corresponder a una manifestación de exacerbación de su enfermedad intersticial o cuadro infeccioso intercurrente. Dilatación del tronco de la arteria pulmonar. Valvulopatía aórtica. Ateromatosis calcica aortica y de sus ramas.